TC DE TÓRAX
HALLAZGOS: Árbol tráqueo-bronquial principal permeable. Tenues opacidades nodulares mal definidas del segmento superior del LII, posiblemente inflamatorias. No se observa derrame pleural ni neumotórax. No se observa linfonodos mediastínicos aumentados de tamaño. Grandes vasos mediastínicos de trayecto y calibre normales. Corazón de tamaño normal, sin derrame pericárdico. Indice de Haller de 2,4. Osteotomia del tercio inferior del esternon, sin signos tomográficos de consolidación osea, el fragmento distal de ve angulado a anterior, lo que corresponde a cambios postquirurgicos.
IMPRESIÓN: Control postoperatorio de pectus excavatum con índice de Haller en límites normales.